Informe de TC de tórax

Hallazgos:
Tráquea y bronquios permeables, de calibre normal. Parénquima pulmonar de estructura conservada. Nódulo de 3 mm en el segmento apical del lóbulo superior derecho. Nódulo de 2 mm en el segmento basal lateral del lóbulo inferior izquierdo. No se observa derrame pleural. Grandes vasos de trayecto y calibre conservado. Placas de ateroma en la pared aórtica. Corazón de tamaño normal. Pericardio sin alteraciones. Linfonodos hiliares y mediastínicos de tamaño normal.

Impresión:
Pequeños nódulos pulmonares de naturaleza indeterminada.